Informe de TC de tórax
Hallazgos: Vía aérea central permeable. Pequeñas bronquiectasias en el segmento basal medial del lóbulo inferior derecho y lingular inferior. 2 nódulos poliédricos, paracisurales en los segmentos basal media y anterior del lóbulo inferior izquierdo. No se observan nódulos mayores de 3 mm. No se observan condensaciones. Corazón de tamaño normal. Pericardio sin alteraciones. Superficies pleurales sin alteraciones. Grandes vasos mediastínicos de calibre y trayecto normal. La aorta ascendente mide 34 mm. y la descendente 30 mm. El tronco de la arteria pulmonar mide 23 mm. No se observan adenopatías mediastínicas aumentados de tamaño. Esqueleto torácico sin alteraciones. Nódulo tiroideo izquierdo de 8 mm
Impresión: Pequeñas bronquiectasias en lóbulo inferior derecho y lingular. Nódulo tiroideo izquierdo.